Hallazgos:
Árbol tráqueo-bronquial principal permeable. No se observa nódulos pulmonares sopechosos. . Ha desaparecido la opacidad focal nodular del lóbulo inferior izquierdo visible en control previo. . Discretas áreas en vidrio esmerilado en el lóbulo inferior derecho, de menor cuantía que en estudio previo. Atelectasias subsegmentaria en el lóbulo inferior derecho, sin cambios. Mínimo enfisema paraseptal apical bilateral sin cambios. Superficies pleurales y pericardio sin alteraciones. Corazón aumentado de tamaño globalmente. Grandes vasos mediastínicos de calibre y trayecto habituales. Ateromatosis cálcica aórtica, de vasos supra aórticos y de arterias coronarias. No se identifica linfonodos mediastínicos aumentados de tamaño. Reservorio de quimioterapia en región pectoral derecha con catéter con extremo distal en vena cava superior. Hernia diafragmática posterior izquierda con contenido adiposo.

Impresión diagnóstica:
Resolución de opacidad pulmonar inferior izquierda. Enfisema pulmonar leve. Cardiomegalia. Ateromatosis cálcica aortocoronaria y de vasos supraaórticos.